Hallazgos: Se logra adecuado contraste a nivel de arteria pulmonar y ramas segmentarias. No se observan defectos de llene sugerentes de trombos. Grandes vasos mediastínicos de trayecto y calibre normal. Arteria pulmonar a nivel de la bifurcación de calibre normal, mide 19 mm. La aorta ascendente mide 25 mm y la descendente mide 20 mm. Cámaras cardiacas de tamaño normal, sin desviación de septo y con relación VD/VI menor a 1. Árbol tráqueo-bronquial principal permeable. Pulmones bien insuflados, sin imágenes de condensación ni nódulos mayores de 3 mm. Mínimo derrame pleural izquierdo asociado a banda atelectásica en el segmento basal posterior del lóbulo inferior izquierdo. No se observa linfonodos mediastínicos aumentados de tamaño.
Impresión: Examen negativo para tromboembolismo pulmonar. Mínimo derrame pleural izquierdo asociado a banda atelectásica.